TC de tórax

Hallazgos:
Vía aérea principal permeable. No se observan focos de condensación. Atelectasias subsegmentarias bibasales. No se observan nódulos pulmonares mayores de 4 mm. Derrame pleural laminar a derecha. Grandes vasos mediastínicos de trayecto y calibre normal. Corazón de tamaño conservado. No se visualiza el lóbulo tiroideo izquierdo. Linfonodos cervicales inferiores, supraclaviculares, mediastínicos prevasculares, subaórticos, paratraqueales superiores e inferiores bilaterales, subcarinales, periesofágicos, paraaórticos, retrocrurales, paracardíacos, hiliares y axilares bilaterales aumentados de tamaño hasta 37 mm en la región axilar izquierda. Mínimo enfisema de partes blandas de la región cervical inferior derecha. Esqueleto torácico sin lesiones destructivas.

Impresión:
Múltiples adenopatías cervicales inferiores, supraclaviculares, mediastínicas, hiliares y axilares bilaterales, posiblemente en contexto de síndrome linfoproliferativo.